TC de tórax

Hallazgos:
Vía aérea principal permeable. No se observa focos de condensación. Persiste nódulo sólido subpleural de 6 mm en el segmento superior del lóbulo inferior izquierdo (imagen 68). No se observa derrame pleural. Grandes vasos mediastínicos permeables y de calibre conservado. Corazón de tamaño normal. Presencia de tejido tímico en el mediastino anterior. Linfonodos mediastínicos de tamaño normal. No se observa adenopatías axilares. Esqueleto torácico sin lesiones destructivas.

Impresión:
Nódulo pulmonar izquierdo estable en tamaño.